Hallazgos: Vía aérea principal permeable. Traqueostomía con extremo del tubo a 31 mm de la carina. Pulmones hipoinsuflados. El compromiso parenquimatoso del lóbulo superior ha disminuido, persistiendo principalmente opacidades en vidrio esmerilado y algunas bandas parenquimatosas densas. Ha aparecido un extenso foco de condensación que compromete el segmento basal anterior del lóbulo inferior derecho. Los focos de condensación de los segmentos basales posteriores han aumentado levemente de tamaño, especialmente a derecha. Banda parenquimatosa densa, asociada a signos de disminución de volumen y material de sutura en la región apical del lóbulo superior izquierdo. Neumotórax laminar anterior derecho. Derrame pleural bilateral leve con densidad de líquido, algo mayor a derecha. Tubo de drenaje en espacio pleural derecho, con extremo distal en la región apical lateral. Estructuras del mediastino sin variaciones significativas. Pequeña imagen lineal hipodensa en vena yugular interna derecha que pudiera corresponder a trombo. Dos catéteres centrales derechos y un catéter central izquierdo, con extremos, uno de ellos en vena cava superior y los otros dos en aurícula derecha. Sonda enteral con extremo infradiafragmático. Tubo de drenaje ingresando por epigastrio, con extremo distal en el mediastino medio a izquierda. Solución de continuidad de las partes blandas de la región epigástrica.
Impresión: Focos de condensación en lóbulos inferiores, de mayor tamaño y extensión que en examen previo. Disminución leve del compromiso pulmonar del lóbulo superior derecho. Derrame pleural bilateral mayor a derecha. Neumotórax laminar derecho. Posible trombosis parcial de vena yugular interna derecha.